TOMOGRAFÍA COMPUTADA DE TÓRAX
HALLAZGOS: Árbol traqueobronquial principal permeable. Pulmones sin imágenes de condensación. Se han resuelto los nódulos menores de 2 mm descritos en examen previo. Los nódulos sólidos de 4 mm de segmento anterior del LSI (Imagen 217) , de 3 mm en el segmento basal posterior del LII (Imagen 303) y de 4 mm en el segmento basal lateral del LID (Imagen 375) sin cambios significativos. No se observa nuevos nódulos pulmonares. No se aprecia derrame pleural. Corazón de tamaño normal. Pericardio sin alteraciones. Grandes vasos mediastínicos de trayecto y calibre normales. No se observa linfonodos mediastínicos aumentados de tamaño. Esqueleto torácico sin lesiones traumáticas ni infiltrativas evidentes. Catéter con reservorio en pared torácica derecha con extremo distal insinuado en aurícula derecha.
IMPRESIÓN: Resolución de los nódulos pulmonares menores de 2 mm descritos previamente. Estabilidad del resto de los nódulos pulmonares, sin aparición de nuevas imágenes.